Tomografía computada de tórax
Hallazgos: Árbol traqueo-bronquial principal permeable. No se observa focos de condensación ni nódulos pulmonares de carácter sospechoso. Atelectasias subsegmentarias en la língula y en ambos lóbulos inferiores, con bronquiolectasias por tracción. No se observa derrame pleural ni neumotórax. Superficie pericárdica sin alteraciones. Corazón de tamaño normal. Grandes vasos mediastínicos de calibre y trayecto normales, con una algunas placas de ateromas mixtas en la aorta descendente. No se observan linfonodos mediastínicos ni hiliares aumentados de tamaño. Esqueleto torácico sin lesiones traumáticas ni infiltrativas evidentes. Ascenso de la unión esofagogástrica, conformando una hernia hiatal
Impresión: Ascenso de la unión esofagogástrica, conformando una hernia hiatal Ateromatosis aórtica leve.